Informe de TC de tórax

Hallazgos:
Árbol traqueobronquial principal permeable. En este estudio mejor insuflado, se aprecian tenues opacidades nodulares en vidrio esmerilado en el segmento posterior del LSD y en segmento superior y a nivel de la bifurcación de los segmentos basales del LID. No se identifican focos de condensación ni nódulos sospechosos. Leve derrame pleural derecho y laminar izquierdo, que ha disminuido respecto a estudio previo. Corazón de tamaño normal, sin derrame pericárdico. Extensas calcificaciones coronarias. Grandes vasos mediastínicos de trayecto y calibre normal. Algunas calcificaciones en el plano sinusal aórtico y mínimas en el arco. No se observan adenopatías mediastínicas ni axilares. Se ha retirado el catéter venoso yugular derecho y se ha instalado uno central derecho de inserción periférica con extremo distal en vena cava superior. Se ha retirado la sonda enteral. Resto sin cambios.

Impresión:
Opacidades nodulares pulmonares derechas, de posible origen inflamatorio infeccioso. Derrame pleural bilateral leve. Resto sin cambios significativos.